Tomografía computada de tórax
Hallazgos: Árbol traqueo-bronquial principal permeable. Atelectasia subsegmentaria lingular inferior. No se observa imágenes de condensación. Nódulo pulmonar de 3 mm de menor tamaño (antes 5 mm) en el segmento ápico-posterior del lóbulo superior izquierdo (imagen 70). Nódulo de 2 mm en el segmento posterior del lóbulo superior derecho (imagen 116), previamente medía 3 mm. No han aparecido nuevos nódulos. No se observa derrame pleural ni neumotórax. Corazón de tamaño normal. No se observa derrame pericárdico. Grandes vasos mediastínicos de calibre normales. Hipoplasia de arteria vertebral derecha. Han disminuido de tamaño de las adenopatías mediastínicas, actualmente la adenopatía de mayor tamaño subcarinal mide 10 mm (antes 17 mm) Persiste engrosamiento parietal neoplásico del esófago distal, que se extiende a través de la curvatura menor gástrica. Esqueleto torácico sin lesiones traumáticas ni infiltrativas evidentes.
Impresión diagnóstica: Han disminuido de tamaño los nódulos pulmonares respecto a estudio previo. Disminución de tamaño de las adenopatías mediastínicas. Resto del estudio sin cambios significativos.